HALLAZGOS: Árbol traqueo-bronquial principal permeable. Numerosos nódulos calcificados en los segmentos lateral del lóbulo medio, língula, segmento apical del lóbulo superior derecho y lóbulo inferior izquierdo, asociados a bandas atelectásicas líneales, la de mayor representación a nivel del lóbulo inferior izquierdo donde se visualiza un acúmulo de nódulos calcificados, el mayor de ellos de 12 mm de diámetro y que se asocia a moderada disminución de volumen del lóbulo inferior izquierdo, todos de aspecto secuelar. No se observan condensaciones ni derrame pleural. Corazón aumentado de tamaño. Calcificaciones en válvula aórtica. Pericardio sin alteraciones. Aorta torácica elongada, su porción ascendente mide 50 mm de diámetro mayor y presenta numerosas placas ateromatosas calcificadas en toda su longitud. Arteria pulmonar aumentada de calibre , mide 31 mm. Vasos supraaórticos de trayecto y calibre normales. Adenopatía paratraqueal superior izquierda de 12 mm. Esqueleto torácico sin lesiones.
IMPRESIÓN: Nódulos pulmonares calcificados bilaterales de aspecto benigno, asociadas a bandas atelectásicas de aspecto cicatricial. Atelectasia parcial del lóbulo inferior izquierdo. Cardiomegalia y calcificación de la válvula aórtica. Dilatación de la aorta ascendente asociada a ateromatosis aórtica. Aumento de diámetro de la arteria pulmonar. Adenopatía mediastínica.